HALLAZGOS: Tráquea y bronquios principales de calibre normal, permeables. Leve derrame pleural bilateral, mayor a derecha, con espesor máximo de 27 mm. No se observan engrosamientos pleurales significativos. Atelectasia subsegmentaria basal posterior del lóbulo inferior derecho. No se imágenes de condensación ni nódulos pulmonares sospechosos. Escasas y tenues opacidades en vidrio esmerilado peribroncovascular en ambos lóbulos superiores, que pueden estar dados por fenómenos congestivos en resolución. Pericardio sin alteraciones. Corazón con leve dilatación ventricular izquierda. Calcificaciones en arterias coronarias. Grandes vasos mediastínicos de calibre conservado. Tronco de la arteria pulmonar mide 30 mm, con relación AP/Ao menor de 1. Placas de ateroma calcificadas parietales aórticas y en vasos supraaórticos. Origen común del tronco braquiocefálico y de la arteria carótida común izquierda, como variante anatómica. No se identifican adenopatías mediastínicas ni axilares. Esqueleto torácico sin lesiones infiltrativas ni destructivas evidentes. Cambios degenerativos en columna dorsal. Nódulo tiroideo en lóbulo derecho de 12 mm parcialmente calcificado.
IMPRESIÓN DIAGNÓSTICA: Leve derrame pleural bilateral, mayor a derecha. Discretos focos de vidrio esmerilado en lóbulos superiores, posiblemente determinado por fenómenos congestivos en resolución. Cardiomegalia con leve dilatación ventricular izquierda. Ateromatosis aortocoronaria y de vasos supraaórticos. Nódulo tiroideo derecho.